Descripción de hallazgos:
Aorta ascendente, arco aórtico y aorta descendente permeables, de trayecto y calibre normales. Los diámetros de la aorta son los siguientes: - Plano valvular aórtico: 24 mm. - Porción sinusal: 28 mm. - Unión sino-tubular: 23 mm - Aorta ascendente: 20 mm. - Arco aórtico transverso: 20 mm. - Aorta descendente: 16 mm. Troncos supraaórticos permeables, sin alteraciones. No se observan defectos de llene en el árbol arterial pulmonar compatibles con trombos. Tronco de la arteria pulmonar de 19 mm de diámetro. Relación VD/VI menor a 1. Ambos valores en rango normal. Corazón de tamaño normal. No se observa derrame pericárdico. Linfonodos mediastínicos e hiliares de tamaño conservado. No se observa derrame pleural. Árbol traqueo-bronquial principal permeable. Pulmones adecuadamente insuflados, sin imágenes de condensación. Esqueleto torácico sin alteraciones significativas.

Impresión diagnóstica:
Examen sin hallazgos patológicos.